HALLAZGOS: Tubo endotraqueal en posición baja, presenta su extremo distal a la altura de la carina. Árbol traqueo-bronquial principal permeable. Condensaciones atelectásicas en ambas bases pulmonares. Opacidades en vidrio esmerilado periféricas en el LSI. Superficies pleurales y pericardio sin alteraciones. Corazón aumentado de tamaño. Como variante anatómica se observa arco aórtico a derecha con arteria subclavia izquierda aberrante. Tronco de la arteria pulmonar de 37 mm de diámetro. No se observan linfonodos mediastínicos aumentados de tamaño. Esqueleto torácico sin alteraciones significativas.
IMPRESIÓN DIAGNÓSTICA: Condensaciones atelectásicas en ambas bases pulmonares. Opacidades en vidrio esmerilado periféricas en el LSI, inespecíficas. Signos de hipertensión pulmonar. Cardiomegalia.